TC de tórax

Hallazgos:
Árbol traqueo-bronquial principal permeable. Pulmones sin imágenes de condensación ni nódulos mayores a 4 mm. Atelectasias subsegmentarias en lóbulo medio y língula. No se observa derrame pleural. Corazón de tamaño normal. Pericardio sin alteraciones. Grandes vasos mediastínicos de trayecto y calibre normales. El tronco de la arteria pulmonar mide 22 mm y la aorta ascendente mide 32 mm de diámetro. Adenopatías prevasculares izquierdas de hasta 12 mm en su eje menor (lateral a la arteria subclavia izquierda en su origen). Linfonodos paratraqueales derechos superiores inferiores prominentes, miden hasta 14 mm en su eje menor. Linfonodo subaórtico de 7 mm en su eje menor. No se observa adenopatías hiliares. Esqueleto torácico sin lesiones traumáticas ni infiltrativas evidentes.

Impresión:
Adenopatías mediastínicas.